TC de tórax
Hallazgos: Se logra adecuado contraste a nivel de arteria pulmonar y ramas segmentarias. No se observan defectos de llene sugerentes de trombos. Arteria pulmonar a nivel de la bifurcación de calibre levemente aumentado, mide hasta 31 mm. Cámaras cardiacas de tamaño normal, sin desviación de septo y con relación VD/VI menor a 1. Árbol tráqueo-bronquial principal permeable, con escaso contenido mucoso en bronquios principales. Grandes vasos mediastínicos de trayecto y calibre normal. Extenso compromiso parenquimatoso, caracterizado por opacidades en vidrio esmerilado bilateral y difuso, con discreto respeto periférico evidente en ambas bases pulmonares. Se asocia a imágenes quísticas del espacio aéreo, principalmente en el LII, que pueden corresponder a neumatoceles. En la base pulmonar derecha existe pequeños focos de relleno alveolar No se observa derrame pleural. No se observa linfonodos mediastínicos aumentados de tamaño.
Impresión diagnóstica: Examen sin evidencia de tromboembolismo pulmonar. Extenso compromiso parenquimatoso caracterizado por opacidades en vidrio esmerilado, considerar dentro de los principales diagnósticos diferenciales una neumonía por germen oportunista (pneumocystis jiroveci), o una neumonía viral. Controlar. Tronco pulmonar principal aumentado de calibre.